TC DE TÓRAX
HALLAZGOS: Tráquea y bronquios principales permeables. Pulmones bien insuflados, respecto a exámenes previos persisten opacidades de distribución peribronquial bilaterales, no se han agregado nuevas opacidades pulmonares, en especial, no observo evidencias de fibrosis pulmonar. Bronquiectasia cilíndrica aislada en la periferia de la língula sin variación. Se han hecho más evidentes algunas áreas lobulares de menor densidad en el lóbulo inferior derecho, que pueden representar atrapamiento aéreo. El corazón, y los grandes vasos del mediastino son de calibre y trayecto normal, no se demostró adenopatías.
IMPRESIÓN DIAGNÓSTICA: Control de enfermedad pulmonar multifocal de distribución peribronquial, que no representado variaciones significativas respecto a último control de año 2013. No se agregado nuevas lesiones pulmonares.